TOMOGRAFÍA COMPUTADA DE TÓRAX

DESCRIPCIÓN DE HALLAZGOS:
Tráquea y bronquios principales permeables. Adenopatías hiliares y mediastínicas estables en tamaño. Grandes vasos mediastínicos de trayecto y calibre normal. No se observa cambios significativos en los tenues micronódulos pulmonares y el patrón de atenuación en mosaico en las bases. No se observa derrame pleural. Corazón de tamaño normal.